Hallazgos: Árbol tráqueo-bronquial principal permeable. Densidades parenquimatosas apicales bilaterales de aspecto residual. Bronquiectasias cilíndricas en ambos pulmones, más destacadas en el LSD, lóbulo medio y língula, algunas con impactación mucosa. Densidades nodulares centrolobulillares periféricas, algunas en árbol en brote, en lóbulo medio y ambas bases pulmonares que corresponde a impactación mucosa de la vía aérea distal o bronquiolitis infecciosa. Condensación de base pleural de 15 x 13 x12 mm en el segmento lateral del lóbulo medio. No se observa derrame pleural. Grandes vasos mediastínicos de trayecto y calibre normal. El tronco de la arteria pulmonar mide 22 mm, la aorta ascendente mide 28 mm y la aorta descendente mide 23 mm. No se observa linfonodos mediastínicos aumentados de tamaño. Corazón de tamaño normal. Nódulo hipovascular de 4mm en el lóbulo tiroideo izquierdo.
Impresión: 1. Bronquiectasias bilaterales. 2. Nódulos centrolobulillares que corresponden a bronquiolitis infecciosa o impactación mucosa de la vía aérea distal 3. Pequeña condensación de base pleural en el lóbulo medio.